Informe de TC de tórax

Hallazgos:
Árbol tráqueo-bronquial principal permeable. Pulmones sin nódulos sospechosos. No se identifican focos categóricos de condensación. Imágenes de atelectasias subsegmentarias en el aspecto posterior de ambos lóbulos inferiores y en la língula, mayores respecto a estudio previo. No se observa derrame pleural significativo. Pigtail pleural con extremo distal en el aspecto posterior y basal del campo pulmonar izquierdo. Pericardio sin alteraciones. Grandes vasos mediastínicos de trayecto y calibre normal. Corazón de tamaño normal. Pequeñas adenopatías paracardíacas izquierdas de hasta 10 mm de eje menor, de mayor tamaño que en estudio previo (antes de 8 mm). Adenopatías en la cadena mamaria interna izquierda de hasta 8 mm.

Impresión diagnóstica:
Atelectasias subsegmentarias bibasales y en la língula. Adenopatías paracardíacas y en cadena mamaria interna izquierdas.